TOMOGRAFÍA COMPUTADA DE TÓRAX
HALLAZGOS: Vía aérea principal permeable. Atelectasia completa del lóbulo inferior izquierdo y atelectasia pasiva del lóbulo superior izquierdo secundario un moderado derrame pleural de este lado. Pequeñas bandas atelectásicas basales derechas. Pequeño nódulo pulmonar derecho (imagen 114), con aspecto de impactación mucosa. Leve enfisema paraseptal. Grandes vasos mediastínicos de calibre normales. Aorta levemente alongada. Corazón de tamaño normal. Leve derrame pericárdico. No se observan linfonodos mediastínicos aumentados de tamaño. No se observa derrame pleural a derecha. Esófago levemente distendido, con sonda enteral con extremo intraabdominal.
IMPRESIÓN DIAGNÓSTICA: Moderado derrame pleural izquierdo. Atelectasia completa del lóbulo inferior izquierdo asociada al derrame. Bandas atelectásicas basales derechas. Leve enfisema pulmonar. Leve derrame pericárdico.